TC de tórax
Hallazgos: Árbol tráqueo-bronquial principal permeable. Grandes vasos mediastínicos de trayecto y calibre normal. Pulmones bien insuflados, sin sombras de condensación. Persiste pequeño nódulo en el segmento basal lateral del lóbulo inferior derecho, de 2 mm, sin variación respecto a examen previo. Tenues opacidades intercisurales derechas, inespecíficas. No se observa derrame pleural. No se observa linfonodos mediastínicos aumentados de tamaño. Calcificaciones coronarias en circunfleja, descendente anterior y derecha.
Impresión: Pequeño nódulo pulmonar derecho, estable. Calcificaciones en arterias coronarias.